TC de tórax

Hallazgos:
Vía aérea principal permeable. Pulmones sin imágenes de condensación ni nódulos mayores a 4 mm. Pequeña imagen quística de 6 mm en segmento basal posterior del lóbulo inferior izquierdo, inespecífica. Atelectasias subsegmentarias bibasales. Superficies pleurales y pericárdicas sin alteraciones. Corazón de tamaño normal. Calcificaciones coronarias. Grandes vasos mediastínicos de calibre y trayecto normales. El tronco de la arteria pulmonar mide 26 mm y la aorta ascendente mide 31 mm. Calcificaciones en la pared aórtica. No se observan linfonodos mediastínicos mayores a 10 mm. Algunos linfonodos supraclaviculares izquierdos de hasta 9 m, inespecíficos. Esqueleto óseo sin lesiones destructivas. Cambios degenerativos a nivel de la columna torácica. Tiroides aumentada de tamaño, con nódulos hipodensos bilaterales. Pequeñas hernias diafragmáticas posteriores con contenido adiposo.

Impresión:
Sin evidencias de diseminación. Bocio nodular. Ateromatosis aortocoronaria.